Hallazgos: Se logra adecuado contraste a nivel de arteria pulmonar y ramas segmentarias. No se observan defectos de llene sugerentes de trombos. Arteria pulmonar a nivel de la bifurcación de calibre normal. Cámaras cardiacas de tamaño normal, sin desviación de septo y con relación VD/VI menor a 1. Aorta y grandes vasos mediastínicos de trayecto y calibre normal, no se observa flaps de disección, formaciones aneurismáticas ni trombos murales. Árbol tráqueo-bronquial principal permeable. Pulmones bien insuflados, se observan bandas atelectasicas en LSI y bibasales, mayor a izquierda. No se observa nódulos sospechosos. No se observa derrame pleural. No se observa linfonodos mediastínicos aumentados de tamaño. Pequeña diafragmática izquierda la cual se encuentra caracterizada en examen de abdomen contemporáneo.
Impresión: Examen negativo para tromboembolismo pulmonar y síndrome aórtico agudo. Bandas atelectasicas bibasales y en LSI.